Hallazgos: Árbol traqueo-bronquial principal permeable. Engrosamiento de las paredes bronquiales difuso. Secreciones traqueales y en bronquio fuente derecho. Enfisema centrolobulillar moderado y paraseptal leve. Cambios de aspecto cicatricial apicales derechos caracterizados por bronquiectasias, algunas calcificaciones y tractos fibróticos. Han aparecido algunas opacidades de relleno alveolar y en vidrio esmerilado peribroncovasculares en el segmento lateral del lóbulo medio. Algunos nódulos pulmonares derechos calcificados. No se identifica nódulos sospechosos. Superficie pleural y pericardio sin alteraciones. Corazón aumentado de tamaño. Calcificación valvular aórtica y calcificaciones en arterias coronarias. Grandes vasos mediastínicos de trayecto conservado. Tronco de la arteria pulmonar aumentado de calibre, mide 32 mm. Calcificaciones en arco aórtico, aorta descendente, tronco braquiocefálico y subclavia izquierda. Linfonodos mediastínicos de tamaño conservado. Calcificación de un linfonodo hiliar derecho. No se identifican lesiones óseas traumáticas ni destructivas. Nódulo tiroideo izquierdo calcificado. Pequeño cálculo calcificado en el cuello vesicular. Quiste hepático izquierdo de 42 mm. Quistes parapiélicos renales izquierdos.
Impresión: Aparición de relleno alveolar y vidrio esmerilado en el lóbulo medio, que puede ser de origen inflamatorio. Enfisema pulmonar moderado. Cardiomegalia. Dilatación del tronco arteria pulmonar. Ateromatosis aortocoronaria. Nódulo tiroideo izquierdo. Colelitiasis.